Informe de TC de tórax

Hallazgos:
Árbol tráqueo-bronquial principal permeable. Elevación del hemidiafragma izquierdo, sin cambios. Grandes vasos mediastínicos de trayecto y calibre normal. Ateromatosis cálcica del cayado de la aorta y troncos supraaorticos Pulmones bien insuflados, sin sombras de condensación, en su parénquima se identifican múltiples quistes distribuidos en forma difusa, el mayor de ellos mide 2.3 cm y se ubica en el segmento anterior del lobulo inferior derecho. No presentan variaciones. Diminutos granulomas calcificados de menos de 3 mm. en ambos pulmones, sin cambios. No se identifica nódulos no calcificados. No se observa derrame pleural. No se observa linfonodos mediastínicos aumentados de tamaño. Corazón de tamaño normal.

Impresión:
Ateromatosis cálcica de la aorta. Quistes pulmonares, sin cambios. Pequeños nodulos de aspecto benigno (calcificados) estables.